Informe de TC de tórax

Hallazgos:
Tráquea y bronquios fuentes permeables. Han aumentado de forma significativa los signos de enfermedad pulmonar intersticial fibrosa, caracterizados por severo panal de abeja que compromete completamente los segmentos basales bilaterales, la língula y en parte la periferia de los lóbulos superiores. Se asocia a engrosamiento de las paredes bronquiales, mayor en lóbulos inferiores. Engrosamiento septal y focos de condensación confluentes en los segmentos basales del lóbulo inferior izquierdo y la língula. Atelectasias subsegmentarias en ambos lóbulos superiores. No se observa derrame pleural significativo ni neumotórax. Corazón de tamaño con conservado. No se observa derrame pericárdico. Grandes vasos mediastínicos de trayecto y calibre normal. Placas de ateroma calcificadas en arco aórtico. Tronco de la arteria de calibre conservado, mide 25 mm. Adenopatías paratraqueal izquierdas, de hasta 11 mm. Cambios degenerativos a la columna dorsal.

Impresión diagnóstica:
Aumento significativos de los signos de enfermedad pulmonar intersticial fibrosa, asociado engrosamiento septal y focos de condensación confluentes en lóbulo inferior izquierdo y língula, que podría tener un origen inflamatorio infeccioso. Atelectasias subsegmentarias en lóbulos superiores. Adenopatías mediastínicas. Ateromatosis aórtica.